TC de tórax

Hallazgos:
Persisten nódulos y masas pulmonares cavitadas comprometiendo todos los lóbulos pulmonares. Los nódulos pulmonares de discreto menor tamaño con respecto al examen anterior. Las masas pulmonares cavitadas permanecen estables, con mayor licuefacción de su contenido y presencia de nivel hidroaéreo. Condensación cavitada en el segmento posterior del lóbulo superior derecho, sin cambios. No han aparecido lesiones pulmonares nuevas. Condensación atelectásica del lóbulo inferior izquierdo. Se mantiene derrame pleural bilateral, aunque de mayor cuantía a izquierda. Grandes vasos mediastínicos de trayecto conservado. Mayor dilatación del tronco de la arteria pulmonar, que mide 39 mm. (En el examen previo midió 35 mm) Corazón aumentado de tamaño. Persiste moderado derrame pericárdico. Linfonodos mediastínicos e hiliares menores a 10mm. Línea venosa subclavia derecha, con su extremo ubicado a nivel de la vena cava superior Sonda enteral avanzada hasta el estomago. Lesiones hipodensas esplénicas, sin variación . Leve cantidad de liquido libre intraperitoneal.

Impresión:
Masas y nodulos pulmonares bilaterales, la mayoria cavitados, compatibles con aspergilosis invasiva, respecto a estudio previo algunas lesiones tienen discreto menor tamaño. No hay nuevas lesiones. Moderado derrame pleural bilateral, de mayor cuantia que examen previo, atelectasia pasiva LII. Mayor dilatacion del tronco de la arteria pulmonar, acentuada cardiomegalia. Moderado derrame pericaridico. Lesiones hipodensas esplenicas, que en este contexto sugieren abcesos, sin variacion.